Hallazgos: Examen técnicamente adecuado, con buena opacificación de la arteria pulmonar y sus ramas. Defectos de llene centrales asociado a leve dilatación de las arterías principal derecha, arteria para el lóbulo superior derecho, arteria para segmento medial del lóbulo medio, arteria para lóbulo inferior derecho y para todos los segmentos basales de este mismo lóbulo, arteria para el segmento anterior del lóbulo superior izquierdo, arteria para el segmento lingular superior, y ramas para los segmentos basal posterior y lateral y anteromedial del lóbulo inferior izquierdo. Tronco de la arteria pulmonar de 21 mm de diámetro. Cámaras cardiacas de tamaño conservado, con relación VD/VI < 1. Grandes vasos mediastínicos sin alteraciones. No se observan linfonodos mediastínicos aumentados de tamaño. Superficies pleurales y pericardio sin alteraciones. Árbol traqueo-bronquial principal permeable. No se observan imágenes de condensación ni nódulos. Esqueleto torácico sin lesiones.
Impresión diagnóstica: Signos de trombo embolismo pulmonar de aspecto agudo bilateral, sin signos de sobrecarga cardíaca derecha.